Tomografía computada de tórax
Hallazgos: Aorta torácica de calibre y trayecto conservados en todos sus segmentos. No se observa flap de disección, hematoma intramural ni cambios inflamatorios periaórticos. Troncos supraaórticos, tronco celíaco, arteria mesentérica superior y arterias renales permeables. El origen de las arterias coronarias es normal. No se observa defectos de llene en el árbol arterial pulmonar compatible con trombos. Tronco de la arteria pulmonar de 22 mm de diámetro. Cámaras cardíacas de tamaño conservado, con relación VD/VI <1. Leve ateromatosis cálcica de la aorta abdominal. No se observa linfonodos mediastínicos e hiliares mayores a 10 mm. Superficies pleurales y pericardio sin alteraciones. Árbol traqueo-bronquial principal permeable. No se observa imágenes de condensación ni nódulos sospechosos. Pequeño nódulo sólido en el segmento lateral del lóbulo medio de 4 mm. Atelectasias subsegmentarias bibasales. Enfisema paraseptal sustancial en los segmentos apicales de los lóbulos superiores y superiores de los lóbulos inferiores. Enfisema centrolobulillar bilateral moderado. Esqueleto torácico sin lesiones traumáticas ni destructivas. Leve engrosamiento suprarrenal izquierdo.
Impresión: Enfisema pulmonar. Ateromatosis aórtica.